Descripción de hallazgos: Árbol traqueo-bronquial principal permeable. Pulmones adecuadamente insuflados, sin imágenes de condensación. Bandas atelectásicas en la base del lóbulo medio. Leves secuelas post-actínicas periféricas en el LSI. Nódulo calcificado en forma difusa, de aspecto benigno, de 3 mm de diámetro en el segmento basal lateral del LII. Superficies pleurales y pericardio sin alteraciones. Corazón de tamaño normal. Grandes vasos mediastínicos de trayecto y calibre normales. No se observan linfonodos mediastínicos aumentados de tamaño. Esqueleto torácico sin lesiones traumáticas ni infiltrativas evidentes. Cambios degenerativos de la columna dorsal. Mastectomía izquierda.
Impresión diagnóstica: Examen sin evidencia de enfermedad neoplásica del tórax.